Tomografía computada de tórax

Hallazgos:
Tráquea y bronquios principales permeables. En el pulmón derecho se observan 5 nódulos, 3 de ellos de contornos irregulares o lobulados, el mayor de los cuales se ubica en el segmento anterior y mide 9 mm de diámetro. Su morfología poliédrica. En el pulmón izquierdo se observan seis nódulos en el lóbulo superior, el mayor de los cuales se ubica en el segmento apico posterior y mide 5 mm. Este presenta contornos espiculados. Granuloma calcificado en la língula de 6 mm. En la periferia de ambos pulmones se observan opacidades lineales irregulares asociados a aumento de densidad en vidrio esmerilado y bronquiectasias por tracción, hallazgos compatibles con una enfermedad intersticial difusa. En las regiones inferiores el aumento de densidad de algunas áreas le da aspecto en mosaico al parénquima pulmonar. Estas alteraciones presentan predominio en las regiones inferiores. Grandes vasos de calibre normal. Ateromatosis aórtica y de arterias coronarias. Linfonodos calcificados en el mediastino e hiliar izquierdo. Corazón de tamaño normal. No se observan linfonodos hiliares o mediastínicos aumentados de tamaño. No se observan lesiones óseas.

Impresión:
Nódulos pulmonares bilaterales de aspecto tomográfico indeterminado, algunos de los cuales pueden corresponder a metástasis, especialmente los de mayor tamaño y morfología irregular. Enfermedad pulmonar intersticial sin características de UIP. Ateromatosis aórtica y de arterias coronarias.